Hallazgos:
Árbol traqueo-bronquial principal permeable. Pulmones adecuadamente insuflados, sin imágenes de condensación. El pequeño nódulo del LSD en este estudio impresiona corresponder a cruce de estructuras vasculares. Persiste el nódulo del LID de 4 mm (imagen 197), sin cambios. Nódulo calcificado 2 mm de diámetro en el segmento basal lateral del LII (imagen 238), benigno. Superficies pleurales y pericardio sin alteraciones. Corazón de tamaño normal. Ateromatosis calcificada aortica. Calcificaciones coronarias. Grandes vasos mediastínicos de trayecto y calibre normales. No se observan linfonodos mediastínicos aumentados de tamaño. Esqueleto torácico sin lesiones traumáticas ni infiltrativas evidentes.

Impresión:
Pequeño nódulo del lóbulo inferior derecho sin cambios respecto a estudio previo. Ateromatosis calcificada aortica y coronaria.